Informe de TC de tórax
Hallazgos: Se obtiene contraste adecuado de la arteria pulmonar y sus ramas. El tronco de la arteria pulmonar se observa discretamente dilatada, mide aproximadamente 3,3 cm. de diámetro. En rama segmentaria basal posterior del lóbulo inferior derecho se identifica un pequeño defecto de llene central compatible con trombo. No se observa focos de condensación pulmonar. Cámaras cardíacas de tamaño normal. Relación ventriculo derecho y ventrículo izquierdo menor a 1. Se observa dos arterias bronquiales derechas normotópicas que nacen en aorta descendente proximal a la altura de la sexta vértebra dorsal, una de ellas desde la cara anterior y la otra desde la cara infero medial. Esta última se observa dilatada alcanzando 3,4 mm. La arteria bronquial izquierda es ectópica, nace en aorta descendente cara anterior a la altura de la séptima vértebra dorsal. Mide 2,8 mm. de diámetro. Esteatosis hepática.
Impresión: Tromboembolismo pulmonar segmentaria del lóbulo inferior derecho. Discreta dilatación de arterias bronquiales.